TC DE TÓRAX
HALLAZGOS: No se observan defectos de llene endovasculares en el árbol arterial pulmonar compatibles con trombos. Tronco de la arteria pulmonar de 29 mm de diámetro. Relación VD/VI < 1. Ambos valores en rango normal. Delgada banda hipodensa , laminar, en relación al aspecto lateral izquierdo del tronco de la arteria pulmonar , de aspecto artefactual. Grandes vasos mediastínicos de disposición normal. Linfonodos mediastínicos de tamaño normal. Corazón de tamaño normal. No hay derrame pericárdico. Derrame pleural laminar bilateral. Árbol traqueo-bronquial principal permeable. Condensaciones atelectásicas en ambos lóbulos inferiores. Esqueleto torácico sin lesiones.
IMPRESIÓN: Examen negativo para tromboembolismo pulmonar. Condensaciones atelectásicas y derrame en la bases.